Informe de TC de tórax
Antecedentes clínicos: Obs disección aórtica.
Hallazgos: Aorta torácica de trayecto y calibre conservado, sin hallazgos sugerentes de disección o hematoma. La aorta ascendente mide 36 mm y la aorta descendente 26 mm. El nacimiento de las arterias coronarias es normal. Arteria pulmonar de calibre conservado. Corazón de tamaño normal. Pericardio sin alteraciones. No se observan adenopatías hiliares o mediastínicas. Esófago de grosor y morfología normal. Troncos supraaórticos de trayecto y calibre conservado. Tráquea y bronquios permeables. No se observan focos de condensación o nódulos sospechosos. No se observa derrame pleural. Estructura ósea sin lesiones.
Impresión diagnóstica: Examen sin hallazgos sugerentes de enfermedad aórtica aguda.